TOMOGRAFÍA COMPUTADA DE TÓRAX

HALLAZGOS:
Árbol traqueo-bronquial principal permeable. Opacidades reticulares intralobulillares, áreas de atenuación en vidrio esmerilado y bronquiolectasias por tracción en ambos campos pulmonares, de predominio a izquierda. No se observa panalización. Los hallazgos descritos no presentan variaciones significativas respecto a examen previo. Nódulos pulmonares de 3 mm en el segmento lateral del lóbulo medio y de 5 mm en el segmento superior del LID, sin cambios significativos respecto a examen previo. Superficies pleurales y pericardio sin alteraciones. Corazón de tamaño normal. Grandes vasos de trayecto y calibre conservados. Ateromatosis cálcica aórtica y de arterias coronarias. Reservorio de quimioterapia en región pectoral izquierda, con catéter subclavio izquierdo con su extremo en aurícula derecha. Defecto de llene hipodenso a nivel de la confluencia de las venas yugular interna y subclavia izquierdas, con aspecto de un trombo. Linfonodos hiliares y mediastínicos normales. Esqueleto torácico sin lesiones.

IMPRESIÓN:
Enfermedad pulmonar intersticial fibrosa, estable respecto a examen previo. Nódulos pulmonares, estables respecto a examen previo. Trombosis venosa a nivel de la confluencia de las venas yugular interna y subclavia izquierdas. De estimarse necesario se sugiere estudiar con Doppler venoso.